TOMOGRAFÍA COMPUTADA DE TÓRAX
HALLAZGOS: Tráquea y bronquios de calibre normal, permeables. No se han agregado áreas de condensación. Enfisema pulmonar bilateral asociado a discretas imágenes nodulares pulmonares de hasta 4 mm, algunas de mayor tamaño y otras sin cambios respecto del control previo. Se han agregado lesiones nodulares nuevas no mayor de 3 mm. Se ha agregado retículo periférico subpleural bilateral de ambos lóbulos superiores e inferiores. No se ha agregado derrame pleural. Corazón de tamaño normal. Ateromatosis aórtica de troncos vasculares supraaórticos y coronarias, sin cambios. Dilatación de la aorta ascendente 24 mm, sin variación. No se han agregado adenopatías mediastino. Catéter yugular derecho con extremo distal en vena cava superior. No se han agregado lesiones óseas.
IMPRESIÓN: Aparición de signos de un compromiso intersticial, posiblemente relacionado al tratamiento con quimioterapia. Algunos nódulos de leve mayor tamaño que pueden estar en el contexto inflamatorio. Se sugiere control. Resto del estudio sin variaciones.